Hallazgos:
La tráquea se observa prominente. En ambos pulmones se observan bronquiectasias cilíndricas y varicosas de distribución difusa asociado a impactación mucosa de la vía aérea. A estas bronquiectasias se suma un patrón lineal que en parte corresponde a bronquiolectasias con algunos nódulos centrolobulillares con morfología de árbol en brote. En los lóbulos superiores se observa disminución de volumen y retracción con focos de relleno alveolar de distribución periférica con escasos focos también de relleno alveolar en los lóbulos inferiores. En el segmento lateral del lóbulo inferior izquierdo se observa un nódulo de 1,7 cm y amplia base pleural. En el mediastino los grandes se visualizan de configuración y calibre normal. Calcificaciones parietales aórticas. El corazón impresiona de tamaño conservado. El corazón está rotado e impresiona de tamaño normal. No se observan linfonodos hiliares o mediastínicos aumentados de tamaño.

Impresión diagnóstica:
Bronquiectasias bilaterales asociado a áreas de impactación mucosa y condensación en los lóbulos superiores, que más probablemente corresponden a secuelas de una enfermedad infecciosa. Se sugiere descartar un microbacterium avium y aspergilosis entre otras causas.